Hallazgos: Examen técnicamente adecuado, con buena opacificación de la arteria pulmonar y sus ramas. Defectos de llene compatibles con trombos en ramas arteriales segmentarias para el lóbulo superior derecho, lóbulo medio y lóbulo inferior derecho y en los segmentos basales del lóbulo inferior izquierdo. Tronco de la arteria pulmonar de calibre normal, mide 26 mm de diámetro. Cámaras cardiacas de tamaño conservado, con relación VD/VI mayor a 1. Signos de hipertrofia ventricular izquierda Aorta torácica de calibre conservado con Placas ateromatosas calcificadas No se observan linfonodos mediastínicos aumentados de tamaño. Derrame pleural izquierdo laminar. Pericardio sin alteraciones. Árbol traqueo-bronquial principal permeable.. Nódulo pulmonar cavitado, levemente espiculado de 10 mm en el segmento anterior del lóbulo superior derecho, y otro de 10 mm , sólido en el segmento medial del lóbulo medio. Se observa otro nódulo espiculado con pequeña cavitación en el segmento apical del lóbulo inferior de 11 mm. Adenopatias hiliares derechas asociado a aumento del tamaño de linfonodos pretraqueales de hasta 7 mm. Sonda marcapasos bicameral.
Impresión diagnóstica: Tromboembolismo pulmonar segmentario y subsegmentario bilateral de aspecto agudo, con signos de sobrecarga ventricular derecha. Nódulos pulmonares derechos con tendencia a la cavitación, se sugiere descartar implantes secundarios. Derrame pleural laminar izquierdo Ateromatosis aortica.